Tomografía computada de tórax

Hallazgos:
Árbol traqueo-bronquial principal permeable. Sin imágenes de condensación. Nódulo de 4 mm (imagen 78) calcificado en segmento basal lateral LID de aspecto granulomatoso y nódulo de 3 mm (imagen 64) en vidrio esmerilado ubicado en língula. Bandas atelectásicas subsegmentarias bibasales y leve retículo en relación a zonas de declive, secundario a hipoventilación. Derrame pleural bilateral leve. Corazón de tamaño normal. Pericardio sin alteraciones. Grandes vasos mediastínicos de trayecto y calibre normales. Masa de partes blandas lateralizada izquierda del mediastino que se extiende de la región troncos supraaórticos rodeando parcialmente extendiéndose hasta la cercanía del hilio izquierdo, de aspecto adenopático. Adenopatía retrocrurales y paraesofágicas. Linfonodos axilares izquierdo levemente aumentados de tamaño. Esqueleto torácico con cambios degenerativos. Sin lesiones infiltrativas ni traumáticas evidentes.

Impresión:
No se observan imágenes de condensación. Leve derrame pleural bilateral asociado a bandas atelectásicas subsegmentarias bibasales. Nódulos no sospechosos. Adenopatías mediastínicas y retrocrurales.